TC de tórax
Hallazgos: Tráquea y bronquios principales permeables. Múltiples nódulos pulmonares más abundantes en las bases que miden entre pocos milímetros y hasta 15 mm, de forma irregular. En el segmento apical del lóbulo inferior derecho se observa dos áreas también nodulares, pero de mayor tamaño, 3 y 4 cm y con broncograma aéreo. Derrame pleural bilateral de leve cuantía, asociado a algún grado de atelectasia basal posterior bilateral. Aorta torácica de calibre normal, calcificación de arco y las arterias coronarias. Corazón de tamaño normal. No hay engrosamiento ni derrame del pericardio. Se observa algunas lesiones óseas escleróticas costales, en la escápula izquierda. Hay algunas adenopatías prevasculares, para traqueales inferiores y subcarinales en el mediastino de hasta 12 mm de diámetro mayor, no confluentes.
Impresión: Múltiples nódulos pulmonares, que sugieren diseminación neoplásica hematógena. Las dos lesiones pulmonares de mayor tamaño en el lóbulo inferior derecho también pueden corresponder a focos de condensación. Derrame pleural bilateral. Adenopatías mediastínicas no confluentes. Lesiones óseas escleróticas que sugieren implantes secundarios.